TC de tórax
Hallazgos: Se obtiene contraste adecuado en la arteria pulmonar y sus ramas. El tronco de la arteria pulmonar se observa de calibre normal. No se observa defectos de llene sugerentes de trombo. Cámaras cardiacas de tamaño normal. La relación ventrículo derecho-ventrículo es menor de uno. No se observa focos de condensación. Nódulo subpleural de 5 mm de diámetro en el segmento basal lateral del lóbulo inferior izquierdo.
Impresión: Examen negativo para tromboembolismo pulmonar. Nódulo subpleural de naturaleza indeterminada en el lóbulo inferior izquierdo.